TC de tórax

Hallazgos:
En el territorio vascular pulmonar no se observan defectos de llene que sugieran tromboembolismo. El tronco de la arteria pulmonar principal mide 22 mm. Corazón de tamaño normal. La relación VD - VI es menor de 1. Derrame pericárdico laminar. Aorta de calibre y trayecto normal. Vasos supra aórticos permeables. Linfonodos mediastínico de tamaño normal. No se observa dilatación de arterias bronquiales. Tráquea y bronquios permeables y de calibre conservado. Secreciones en la tráquea. Enfisema pulmonar centro lobulillar. Bandas atelectásicas bilaterales y leve condensación subpleural basal posterior bilateral.

Impresión diagnóstica:
Sin hallazgos de tromboembolismo pulmonar. Enfisema pulmonar. Fenómenos atelectásicos bilaterales. Leve derrame pericárdico.